TC de tórax
Descripción de hallazgos: En ambos campos pulmonares hay múltiples focos nodulares con densidad en vidrio esmerilado relativamente bien delimitados, que miden entre 14 y 18 mm, y un nódulo sólido en el segmento basal posterior del lóbulo inferior izquierdo, de límites poco definidos, de aproximadamente 8 mm. Dos lesiones cistoídeas en el lóbulo inferior izquierdo. Aorta y arteria pulmonar de calibre normales, no observo adenopatías mediastínicas, calcificaciones en la aorta ascendente. No observo alteraciones pericárdicas. Múltiples linfonodos de diámetro menor a 10 mm en ubicación aortopulmonar y subcarinal.
Impresión diagnóstica: Múltiples opacidades nodulares en vidrio esmerilado en ambos campos que según informe de estudio previo serían persistentes, entre las posibilidades diagnósticas se encuentra manifestación atípica de neumonía organizada-fibrosis nodular, y desórdenes linfoproliferativos, entre otros.